Informe de TC de tórax
Antecedentes clínicos: Control de salud.
Hallazgos: Vía aérea principal permeable. No se observa focos de condensación ni nódulos pulmonares sospechosos, tampoco derrame pleural. Grandes vasos mediastínicos de calibre normal. Corazón de tamaño normal, no se observa derrame pericárdico. Linfonodos mediastínicos normales. Sin lesiones óseas de carácter destructivo.
Impresión diagnóstica: Sin hallazgos patológicos.